TC de tórax

Descripción de hallazgos:
Aorta torácica de calibre y trayecto conservado en todos sus segmentos. No se observan flaps de diseccion, trombos murales, úlceras ni areas de estenosis significativa. Placas parietales calcificadas en aorta y arterias coronarias. No se observan defectos de llene endovasculares en el árbol arterial pulmonar compatibles con trombos. Tronco de la arteria pulmonar de 29 mm de diámetro. Relación VD/VI menor a 1. Corazón de tamaño normal. Linfonodos mediastínicos de tamaño normal. Superficies pleurales y pericardio sin alteraciones. Árbol traqueo-bronquial principal permeable. Pulmones adecuadamente insuflados, sin imágenes de condensación ni nódulos. Contenido denso en vesícula compatible con colelitiasis.Diverticulosis de colon.

Impresión:
Ateromatosis de aorta y ramas principales.